Informe de TC de tórax

Descripción de hallazgos:
Arbol tráqueo-bronquial principal permeable, con leve engrosamiento bilateral de las paredes bronquiales. No se observan imágenes de condensación. Minimo enfisema en lóbulos superiores con una bula en el segmento anterior del lóbulo superior izquierdo de hasta 36 mm. Nódulo pulmonar en segmento basal ántero-medial del lóbulo inferior izquierdo de 3 mm (Img 125). No se observa derrame pleural. Derrame pericárdico laminar. Corazón de tamaño normal. Ateromatosis de arterias coronarias. Grandes vasos mediastínicos de calibre y trayecto conservados. Calcificaciones parietales aórticas y de troncos supraaórticos. Imagen hipodensa endoluminal en tronco venoso braquiocefálico izquierdo que puede corresponder a trombo o artefacto de flujo. Esófago con contenido líquido. No se observa linfonodos mediastínicos aumentados de tamaño. Esqueleto torácico sin lesiones traumáticas ni destructivas.

Impresión:
Pequeño nódulo pulmonar del lóbulo inferior izquierdo de naturaleza indeterminada. Enfisema pulmonar. Ateromatosis aorto-coronaria.